TC DE TÓRAX

DESCRIPCIÓN DE HALLAZGOS:
Vía aérea central permeable. No se identifican imágenes de condensación. En el nódulos pulmonares se persisten sin cambios significativos, excepto por un nódulo del segmento anteromedial del lóbulo inferior izquierdo, actualmente mide 12 mm, y en estudio previo medía 10 mm (imagen 209). Lesiones cicatriciales apicales sin cambios. Superficies pleurales y pericardio sin alteraciones. Corazón de tamaño normal. Grandes vasos mediastínicos de calibre y trayecto conservados. Linfonodos paracardíacos derechos de hasta 4 mm, estables. No se identifican otros linfonodos mediastínicos aumentado de tamaño. Esqueleto torácico sin lesiones óseas traumáticas ni destructivas evidentes. Espondilosis dorsal. Reservorio de quimioterapia pectoral izquierdo con extremo distal en vena cava superior.

IMPRESIÓN DIAGNÓSTICA:
Neoplasia de colon en control. Leve aumento de tamaño de un nódulo pulmonar basal izquierdo. Resto de los nódulos sin cambios. Pequeñas adenopatías paracardíacas derechas, estables.